HALLAZGOS:
Árbol tráqueo-bronquial principal permeable. Grandes vasos mediastínicos de trayecto y calibre normal. Pulmones bien insuflados, sin imágenes de condensación. Nódulo sólido de 4 mm en el segmento superior del lóbulo inferior derecho (imagen 97). Nódulo solido de 4 mm en el segmento anterior del lóbulo superior izquierdo (imagen 84). Nódulo sólido de 3 mm en el segmento basal anteromedial del lóbulo inferior izquierdo (imagen 123). No se observa derrame pleural. No se observa linfonodos mediastínicos aumentados de tamaño. Corazón de tamaño normal.

IMPRESIÓN:
Pequeños nódulos pulmonares de naturaleza indeterminada.